TC de tórax
Descripción de hallazgos: Árbol traqueo bronquial principal permeable. Pulmones adecuadamente insuflados, sin imágenes de condensación. Nódulo sólido calcificado de 3 mm en el segmento posterior del lóbulo superior derecho, sin cambios. No se observa derrame pleural ni neumotórax. Vasos mediastínicos de trayecto y calibre normales. Corazón de tamaño normal. Persiste cuerpo extraño lineal ocupando aurícula y ventrículo derecho sin cambios. No se observan trombos en relación a cuerpo extraño. Disminución de tamaño de remanente tímico. No se observan linfonodos mediastínicos ni hiliares mayores de 10 mm.
Impresión diagnóstica: Control de linfoma de Hodgkin. Examen sin cambios significativos con respecto a control previo. Cuerpo extraño en aurícula y ventrículo derecho, sin cambios.